INFORME DE TC DE TÓRAX

HALLAZGOS:
Tráquea y bronquios principales permeables. Engrosamiento de las paredes bronquiales y bronquiectasias cilíndricas en el lóbulo superior derecho, con áreas de impactación mucosa distal bilateral. Densidades nodulares centrolobulillares, más evidente en el lóbulo superior derecho. Atelectasia en el segmento posterior del lóbulo superior derecho, con pequeñas calcificaciones en el interior. Los restantes segmentos del LSD presentan menor número de estructuras vasculares. No se observa focos de condensación ni nódulos sospechosos. Enfisema focal en el segmento basal anterior lóbulo inferior derecho. Superficies pleurales y pericardio sin alteraciones. Corazón de tamaño normal. Ateromatosis cálcica de arterias coronarias. Grandes vasos mediastínicos de trayecto y calibre normales. Ateromatosis cálcica de la aorta descendente. Leve dilatación de arterias bronquiales hasta 2,5 mm. No se observa adenopatías mediastínicas. Esqueleto torácico sin lesiones traumáticas ni destructivas.

IMPRESIÓN:
Bronquiectasias, atelectasia parcial y signos de la vía aérea pequeña en lóbulo del superior derecho. Ateromatosis cálcica aorto- coronaria. Leve dilatación de arterias bronquiales.